INFORME DE TC DE TÓRAX
ANTECEDENTES CLÍNICOS: Disnea. Tabaquismo crónico.
HALLAZGOS: Árbol traqueo-bronquial principal permeable. Enfisema centroacinar y paraseptal de predominio en ambos lóbulos superiores y segmentos superiores de los lóbulos inferiores. Tenues opacidades reticulares subpleurales bibasales. No se observan imágenes de condensación. Superficies pleurales y pericardio sin alteraciones. Corazón de tamaño normal. Grandes vasos mediastínicos de trayecto y calibre normal. No se observan linfonodos mediastínicos aumentados de tamaño. No se observan lesiones óseas traumáticas ni destructivas en el esqueleto torácico. Engrosamiento parietal a la altura de la unión gastroesofágica que se sugiere evaluar dirigidamente. Leve distensión del esófago con contenido líquido en su interior. Leves cambios degenerativos en la columna dorsal.
IMPRESIÓN: Enfisema pulmonar moderado. Engrosamiento parietal en la unión gastroesofágica sospechoso de una lesión neoplásica.